HALLAZGOS: Vía aérea principal permeable. Traqueocele derecho. Algunas áreas parcheadas de vidrio esmerilado bilateral de predominio en tercios medio e inferiores asociado a múltiples nódulos centrolobulillares y áreas de reticulo periférico. Leve enfisema paraseptal en LSD. No se observa focos de condensación. No se identifica nódulos sólidos mayores de 5 mm. Corazón de tamaño normal. Ateromatosis coronaria y aórtica. Grandes vasos mediastínicos de trayecto y calibre conservado. No se identifica linfonodos mediastínicos aumentados de calibre. Linfonodos mediastínicos levemente aumentados de tamaño. Esqueleto torácico sin lesiones infiltrativas ni traumáticas.
IMPRESIÓN: Enfermedad pulmonar intersticial difusa asociada con el tabaco, que corresponde a bronquiolitis respiratoria asociada a enfermedad intersticial y/o neumonia intersticial descamativa. Enfisema pulmonar leve. Ateromatosis aórtica y coronaria.